TC de tórax

Descripción de hallazgos:
Tráquea y bronquios de calibre normal, permeables. Nódulo de 4 mm en segmentos anterior de lóbulo superior derecho (imagen 139), de 3 mm en segmento medial del lóbulo medio (imagen 168), de 2 mm en segmento superior del lóbulo inferior ipsilateral (imagen 171). Otro nódulo con densidad en vidrio esmerilado de 4 mm en segmento superior del lóbulo inferior derecho (imagen 151). Granulomas calcificados de 2 mm en lóbulos superior derecho y lóbulo inferior ipsilateral. Banda parenquimatosa cicatricial en segmentos basal posterior de ambos lóbulos inferiores. No hay evidencias de derrame pleural. Corazón de tamaño normal. Arteria pulmonar de calibre conservado. Aorta de calibre y trayecto normal, con placas de paredes. Calcificación valvular aórtica y en arterias coronarias. Vena cava superior y tronco vasculares supraaórticos de calibres normales. Linfonodos calcificados en hilio pulmonar derecho y subcarinal. Glándula tiroides no visualizada. Ascenso la unión esofagogástrica, con caracteres de hernia. Pared torácica sin lesiones. No se identifican lesiones óseas. Leves cambios degenerativos de la columna dorsal.

Impresión:
Pequeños nódulos en lóbulos superior e inferior del pulmón derecho, de carácter inespecífico. Banda parenquimatosa cicatricial en ambos lóbulos inferiores. Hernia del hiato por deslizamiento. Ateromatosis aortocoronaria.